TC de tórax
Descripción de hallazgos: Árbol traqueo-bronquial principal permeable. No se observa imágenes de condensación. Nódulo de 2 mm en el segmento basal lateral del lóbulo inferior derecho (imagen 228), sin cambio respecto a estudio previo. Nódulos poligonales pericisurales y subpleurales con características de linfonodos intrapulmonares. Superficies pleurales y pericardio sin alteraciones. Leve dilatación del VD. Engrosamiento de la porción basal del septum interventricular de hasta 22 mm. Calcificaciones en el plano valvular aórtico y en arterias coronarias.. Dilatación de la aorta ascendente de hasta 40 mm. Dilatación del tronco de la arteria pulmonar, mide 35 mm. Ateromatosis mixta aórtica y de troncos supraaórticos. No se observan adenopatías axilares, hiliares ni mediastínicas. Tiroides aumentada de tamaño, con nódulos múltiples hipodensos, algunos parcialmente calcificados. Esqueleto torácico sin lesiones de aspecto agresivo. Hemangioma del cuerpo vertebral T11.
Impresión: Pequeño nódulo pulmonar derecho sin cambios respecto a estudio previo. Leve dilatación del VD. Engrosamiento del septum interventricular. Degeneración cálcica valvular aórtica. Dilatación de la arteria pulmonar y de la aorta ascendente sin cambios. Ateromatosis aortocoronaria y supraórtica. Bocio multinodular.